DESCRIPCIÓN DE HALLAZGOS:
Aorta torácica permeable, sin imágenes parietales espontáneamente hiperdensas ni flap de disección. Troncos supraaórticos, origen del tronco celiaco, arteria mesentérica superior y arterias renales permeables. Válvula aórtica tricúspide, con engrosamiento de sus velos y leve insuficiencia, con un área estimada de 0.25 cm2. Las medidas de la raíz de la aorta son (en mm): · Plano valvular: 29. · Región sinusal: 38. · Unión sinotubular: 28. · Aorta ascendente: 29. Tronco de la arteria pulmonar de calibre normal, mide 23 mm. Cámaras cardiacas de tamaño conservado. No se observa derrame pericárdico. Linfonodos mediastínicos de tamaño normal. Vía aérea principal permeable. No se observan focos de condensación. No se observa derrame pleural ni neumotórax.

IMPRESIÓN:
Insuficiencia aórtica moderada.